Informe de TC de tórax
Hallazgos: Árbol traqueo bronquial principal permeable. Bronquiectasias cilíndricas hacia ambas bases pulmonares. No se observan focos de condensación. Algunas bandas atelectásicas bibasales. No se observan nódulos pulmonares sospechosos. Corazón de tamaño normal. Grandes vasos mediastínicos de trayecto y calibre normales. Calcificaciones parietales en arco aórtico y arterias coronarias. No se observan linfonodos mediastínicos aumentados de tamaño. Pequeña hernia hiatal por deslizamiento. Osteocondrosis dorsolumbar, sin lesiones traumáticas de la columna dorsal.
Impresión diagnóstica: Calcificaciones aortocoronarias. Cambios degenerativos de la columna dorsolumbar.